TC de tórax

Hallazgos:
Tráquea y bronquios principales permeables. En la pared posterior de la tráquea intratorácica, donde anteriormente se observaba una solución de continuidad actualmente se observa irregularidad de la pared, sin gas peritraqueal. Ha disminuido significativamente el neumomediastino, de distribución anterior. Ha aumentado el enfisema de partes blandas de pared toracica y abdominal anterior. No se ve neumotorax. Han disminuido significativamente los focos de condensación de los lóbulos inferiores, persistiendo áreas de condensación que comprometen los segmentos basales. Ha aumentado discretamente el derrame pleural bilateral. Sonda enteral por esófago toracico con extremo dirigido al abdomen. Dos vias venosas derechas avanzadas hasta la VCS.